HALLAZGOS:
Tráquea y bronquios principales permeables. Enfisema centrolobulillar de predominio en ambos lóbulo superiores. Patrón reticular intralobulillar periférico de predominio en ambas bases, asociado a algunas bronquiolectasias por tracción. No se observan focos de condensación. Pequeños nodulos calcificados en el pulmón izquierdo. Nodulo subpleural de 3 mm en el segmento lateral del lobulo medio, sin cambios con respecto a examen previo. No se observa derrame pleural. Vasos mediastínicos de calibre normal. Placas cálcicas parietales aórticas. No se observan adenopatías mediastínicas.

IMPRESIÓN:
Enfisema pulmonar con zonas de fibrosis cortical, sin cambios con respecto a examen previo. Nódulos pulmonares calcificados de aspecto benigno. Pequeño nodulo pulmonar de naturaleza indeterminada en el lobulo medio, sin cambios. Ateromatosis cálcica aórtica